TC DE TÓRAX

HALLAZGOS:
Tráquea y bronquios principales permeables, con algunas secreciones a nivel de la tráquea. Moderado neumotórax izquierdo. Derrame pleural izquierdo de leve cuantía, con algunas burbujas aéreas. Tubo de drenaje con extremo distal en región basal posterior del espacio pleural. Atelectasia parcial del lóbulo inferior izquierdo y lóbulo superior izquierdo, con disminución de volumen, de aspecto organizado. No se observan focos de condensación ni nódulos sospechosos. Leve enfisema centrolobulillar. Corazón de tamaño aumentado, cicatriz adelgazada antero septal apical. Ateromatosis cálcica de arterias coronarias, imagen de stent en arteria DA. No se observa derrame pericárdico. Grandes vasos mediastínicos de trayecto y calibre normales. Ateromatosis cálcica de la aorta supraaórticos. Disminución del calibre del tronco venoso braquiocefálico izquierdo , que muestra calcificaciones y contraste discontinua compatible con trombosis antigua no recanalizada. Colaterales venosas a nivel mediastínico. No se observa ganglios mediastínicos aumentados de tamaño. Esqueleto torácico sin lesiones traumáticas ni destructivas.

IMPRESIÓN:
Moderado neumotórax izquierdo. Atelectasia parcial organizada del lóbulo inferior izquierdo y lóbulo superior izquierdo. Leve enfisema pulmonar. Cardiopatía coronaria, cicatriz de infarto antero septal apical. Signos de trombosis crónica del tronco venoso braquiocefálico izquierdo. Ateromatosis aortocoronaria y de troncos supraaórticos.